TC de tórax

Antecedentes:
Observación síndrome paraneoplásico.

Hallazgos:
Vía aérea central principal permeable. Algunas secreciones traqueobronquiales e imagen de impactación mucosa de la vía aérea distal calcificada en el segmento apicoposterior del lóbulo superior izquierdo. No se identifican focos de condensación ni nódulos pulmonares sospechosos. Bandas atelectásicas subsegmentarias bilaterales. Corazón de tamaño normal. Grandes vasos mediastínicos de calibre conservado, permeables. Superficie pleural y pericardio sin alteraciones. No se identifican adenopatías mediastínicas. Esqueleto torácico sin lesiones agresivas. Hernia hiatal por deslizamiento.

Impresión:
Bandas atelectásicas bilaterales. Hernia hiatal.